Informe de TC de tórax
Hallazgos: Masa sólida de contornos mal definidos localizada inmediatamente por sobre la bifurcación de los bronquios para el lóbulo superior derecho, que mide 55 x 47 y 68 mm en sus diámetros transversos y cefalocaudal respectivamente. Hacia medial invade la pleura parietal extendiéndose al mediastino, contactando el contorno lateral derecho de la tráquea y el aspecto más cefálico del bronquio fuente derecho, sin un claro plano de clivaje entre estas estructuras. Además invade estructuras broncovasculares para el lóbulo superior, amputando algunos bronquios subsegmentarios. La lesión descrita asocia engrosamiento septal liso, imágenes en vidrio esmerilado y pequeños nódulos satélites adyacentes. Múltiples nódulos sólidos bilaterales y de distribución al azar, de contornos lobulados o irregulares, que miden hasta 15 mm, algunos de los cuales, particularmente el lóbulo superior derecho, muestran un halo en vidrio esmerilado y miden hasta 18 mm. Enfisema pulmonar centroacinar no confluente y de predominio en lóbulos superiores. Adenopatías hiliares y paratraqueales inferiores derechas de hasta 16 mm. Corazón de tamaño normal. No se visualiza derrame pleural ni pericardico. Grandes vasos mediastínicos de calibre normal. Tronco arteria pulmonar mide 26 mm. Placas ateromatosas calcificadas en la aorta. Extensas calcificaciones en arterias coronarias. Esqueleto óseo sin lesiones de aspecto infiltrativo evidentes.
Impresión: Masa pulmonar de aspecto neoplásico con invasión estructuras broncovasculares del lóbulo superior derecho y extensión al mediastino, asociado a múltiples nódulos sólidos pulmonares bilaterales compatibles con metástasis. Considerar primario pulmonar. Enfisema pulmonar leve. Adenopatías paratraqueales e hiliares derechas. Ateromatosis calcificada aortocoronaria.